TC DE TÓRAX

HALLAZGOS:
Examen técnicamente adecuado, con buena opacificación de la arteria pulmonar y sus ramas. No se observan defectos de llene en el árbol arterial pulmonar compatibles con trombos. Tronco de la arteria pulmonar de 26 mm de diámetro. Cámaras cardiacas de tamaño conservado, con relación VD/VI < 1. Grandes vasos mediastínicos sin alteraciones. Linfonodos subcarinales, para traqueal superior derecho, para aórticos y subaorticos aumentados de tamaño hasta 14 mm de diámetro menor. Superficie pericardio sin alteraciones. Leve a moderado derrame pleural bilateral, asociado a atelectasia pasivas. Árbol traqueo-bronquial principal permeable. Pulmones adecuadamente insuflados, sin imágenes de nódulos > 4mm. Opacidades aisladas en vidrio esmerilado, en lóbulos superiores. Quiste simple en LSD, de 5 mm. Esqueleto torácico sin lesiones. Clics quirúrgicos de nefrectomía bilateral

IMPRESIÓN:
Examen sin evidencias de tromboembolismo pulmonar. Derrame pleural bilateral de moderada a leve cuantía Linfonodos mediasticos aumentados de tamaño